Hallazgos: No se observan defectos de llene sugerentes de trombos. Arteria pulmonar mide 30 mm. Cámaras cardiacas de tamaño normal, sin desviación de septo y con relación VD/VI menor a 1. Árbol tráqueo-bronquial principal permeable. No se observa hematoma intramural, flap de disección ni dilatación de la aórta toráxico ni de los troncos supra-aórticos. Aorta toráxica elongada y tortuosa, con múltiples calcificaciones parietales. Calcificaciones de las arterias coronarias. Pulmones bien insuflados, sin imágenes de condensación. Nódulo de 5 mm en segmento apicoposterior izquierdo y segmento anterior del LSD. Nódulo en vidrio esmerilado en el segmento posterior del LID. Placa pleural calcificada derecha. No se observa linfonodos mediastínicos aumentados de tamaño. En cortes abdominales bajos se observa quiste renal derecho.
Impresión: Sin hallazgos sugerentes de síndrome aórtico agudo o TEP. Ateromatosis aórtica y de arterias coronarias. Nódulos pulmonares derechos de naturaleza indeterminada. Se sugiere control en 3 meses.